Tomografía computada de tórax
Hallazgos: Pulmones adecuadamente insuflados, sin imágenes de condensación. Bandas atelectásicas en ambas bases pulmonares, las que se observan hipoventiladas. Atelectasia subsegmentaria lineal en el segmento lingular inferior. No observo adenopatías mediastínicas, en los hilios pulmonares ni tampoco supraclaviculares. No observo nódulos pulmonares de aspecto sospechoso. Fracturas costales consolidadas a derecha. Calcificaciones aórticas y coronarias, aorta torácica tortuosa. Pequeño nódulo heterogéneo tiroideo derecho.
Impresión diagnóstica: Estudio sin evidencia de diseminación torácica, así como tampoco significativos respecto a controles previos. Ateromatosis aortocoronaria.